TC de tórax
Hallazgos: Persiste sin cambios significativos engrosamiento de la pared traqueal y la estenosis subglótica. Resto del árbol bronquial de calibre normal, permeables, sin lesiones parietales evidentes. La condensación en la língula presenta disminución de tamaño persistinendo pequeño foco de relleno alveolar. Persisten las opacidades en vidrio esmerilado en ambos lóbulos inferiores, agregándose actualmente focos de relleno alveolar en segmento basal posterior de LII. No se observa derrame pleural. Grandes vasos de trayecto y calibre conservado. Corazón de tamaño normal. Linfonodos mediastínicos de tamaño normal. Incidentalmente se observa leve esplenomegalia.
Impresión: Estenosis subglótica y engrosamiento de la pared traqueal, sin cambios significativos. Focos de relleno alveolar de en língula y segmento basal posterior de LII de aspecto infeccioso Leve esplenomegalia.